INFORME DE TC DE TÓRAX

HALLAZGOS:
Árbol traqueo bronquial principal permeable, con algunas secreciones traqueales y en bronquios fuente. Nódulos menores a 3 mm en el segmento posterior del lóbulo superior derecho (imágenes 44,47,52 ,55, 70 y 72). Nódulo de 3 mm en el segmento anterior del lóbulo superior izquierdo (imagen 64). Tenue enfisema centrolobulillar de predominio en lóbulos superiores y quistes aislados bilaterales de hasta 8 mm. Superficies pleurales sin alteraciones. Corazón de tamaño normal. Pericardio sin alteraciones. Grandes vasos mediastínicos de trayecto y calibre conservado. No se identifican linfonodos mediastínicos aumentados de tamaño. Cambios degenerativos multisegmentarios en el esqueleto torácico.

IMPRESIÓN DIAGNÓSTICA:
Pequeños nódulos pulmonares bilaterales de naturaleza indeterminada. Leve enfisema centrolobulillar.